Informe de TC de tórax

Descripción de hallazgos:
Tubo traqueal bien situado. Disminución de calibre del bronquio fuente derecho, sin embargo no se observa ocupación del lumen ni enfisema adyacente. Moderado neumotórax derecho. Gran parte del trayecto del tubo se encuentra ubicado en la cisura mayor y relacionado parcialmente con el neumotórax. Mínimo neumotórax izquierdo. En el parénquima pulmonar se observan focos de menor magnitud que en el examen del día anterior. Ha aumentado levemente el derrame pleural izquierdo. Grandes vasos de calibre y configuración normal. Corazón aumentado de tamaño. Ateromatosis aórtica. Importante enfisema subcutáneo en la pared torácica y neumomediastino en la región superior. Fracturas costales bilaterales. Sonda enteral avanzada hacia el abdomen.

Impresión:
Aumento del neumotórax derecho al comparar con estudio previo. El tubo de drenaje pleural se encuentra ubicado en la cisura mayor, parcialmente relacionado con el neumotórax. Moderado derrame pleural izquierdo. Condensaciones pulmonares bilaterales, que han disminuido al comparar con estudio anterior. Importante enfisema subcutáneo y leve neumomediastino.